TC de tórax
Hallazgos: Se logra adecuado contraste de arteria pulmonar y sus ramas lobares y segmentarias salvo a nivel de las arterias para los segmentos basales del lóbulo inferior izquierdo, donde se observa falta de contraste difuso, posiblemente secundario a aumento de resistencia por moderado derrame pleural y condensación. Las arteria contrastadas son de calibre y trayecto conservados, sin defectos de llene intraluminales sugerentes de trombos. Aorta torácica con calcificaciones parietales. Múltiples adenopatias mediastínicas, paratraqueales, paraesofágicas inferiores, subcarinales de hasta 23mm. Dilatación del esófago con tenue engrosamiento parietal concéntrico, no estenosante a nivel del tercio inferior de aproximadamente 5cm de longitud. Hernia hiatal por deslizamiento. Se observa numerosas lesiones liticas en cuerpos vertebrales , con aplastamiento del cuerpo vertebral de T11. Tambien se observa algunas lesiones liticas costales.
Impresión diagnóstica: Examen sin evidencia de tromboembolismo pulmonar. Engrosamiento parietal esofagico. Múltiples adenopatias mediastinicas. Hernia hiatal por deslizamiento. Lesiones osteoliticas vertebrales y costales. Aplastamiento de T11.